Informe de TC de tórax
Hallazgos: Disminución de calibre de arterias para los segmentos apical y posterior del lóbulo superior derecho, para los segmentos basales del lóbulo inferior derecho y en menor magnitud segmentos basales del lóbulo inferior izquierdo, compatibles con secuelas de tromboembolismo pulmonar. Actualmente no se observan defectos de llene en el interior de los vasos pulmonares, sólo la disminución de calibre descrito. Dilatación de arterias bronquiales. El tronco de la arteria pulmonar mide 24 mm. Corazón con aumento de tamaño del ventrículo derecho y leve desviación del septo al lado izquierdo, significativamente menor que en examen previo. Parénquima pulmonar de estructura conservada, sin focos de condensación. Banda lineal de aspecto atelectásico basal izquierdo y en el segmento posterior del lóbulo superior derecho. En este segmento se observa también leve dilatación bronquial.
Impresión diagnóstica: Secuelas de tromboembolismo pulmonar bilateral con disminución del calibre de arterias para los lóbulos inferiores y el segmento apical y posterior del lóbulo superior derecho. Aumento de tamaño de las cavidades cardiacas derechas significativamente menor que en estudio previo. Dilatación de arterias bronquiales.